Hallazgos: Árbol tráqueo-bronquial principal permeable. Bronquiectasias varicosas ambas bases pulmonares, las que presentan engrosamiento mucoso concéntrico, sin tapones mucosos. Calcificación apical derecha que parece corresponder a un tapón crónico. Pulmones bien insuflados sin imágenes de condensación. Se identifican varios nódulos en vidrio esmerilado de distribución centrolobulillar en los ápices pulmonares y hacia la periferia de los segmentos anteriores que pueden estar en contexto inflamatorio de la vía aérea pequeña. Atelectasias subsegmentarias ambas bases. Leve enfisema pulmonar. Grandes vasos mediastínicos de trayecto y calibre normal. No se observa derrame pleural. No se observa linfonodos mediastínicos aumentados de tamaño. Corazón de tamaño normal. Incidentalmente se aprecia disminución de la densidad hepática compatible con infiltración grasa.
Impresión: Bronquiectasias bibasales con algunos signos inflamatorios. Se sugiere correlacionar con antecedentes clínicos y eventual control imagenológico. Atelectasias subsegmentarias basales. Leve enfisema pulmonar. Esteatosis hepática.